Hallazgos: Adquisición en espiración. Vía aérea principal permeable, con traqueostomía bien posicionada. Focos de condensación peribroncovasculares que comprometen los lóbulos superiores, el lóbulo medio y el segmento superior del lóbulo inferior derecho, similares a examen previo. Moderado a severo derrame pleural bilateral sin signos de complicación, con densidad de agua. Atelectasia completa del lóbulo inferior izquierdo y de gran parte del lóbulo inferior derecho, con secreciones en bronquiales segmentarias y subsegmentarias. No se observa neumotórax. Corazón y vasos del mediastino sin cambios. Catéter central subclavio derecho con extremo distal en vena braquiocefálica derecha. No se observa adenopatías mediastínicas. Resto sin cambios significativos.